Tomografía computada de tórax
Hallazgos: Vía aérea central permeable. No se observan focos de condensación ni nódulos mayores de 5 mm. Nódulo calcificado subpleural de 4,5 mm en segmento lateral del lóbulo medio (imagen 163), benigno. Superficies pleurales sin alteraciones. Corazón de tamaño normal. No se observa derrame pericárdico. Aumento de calibre del tronco de la arteria pulmonar, mide 32 mm. Resto de los grandes vasos mediastínicos de trayecto calibre normales. No se observan adenopatías mediastínicas, hiliares ni axilares. Tampoco hay evidencia de lesiones óseas destructivas.
Impresión: Aumento de calibre del tronco de la arteria pulmonar, lo que puede traducir hipertensión pulmonar.